Informe de TC de tórax
Hallazgos: Aorta torácica permeable; no se observa flap de disección, hematoma parietal ni cambios inflamatorios perivasculares. Presenta extensas placas de ateroma calcificadas y parcialmente calcificadas, algunas de superficie irregular en el arco distal y aorta descendente. Leve dilatación de la aorta supradiafragmática hasta 31 mm. Troncos supraaórticos permeables, placa de ateroma en el origen de la arteria subclavia izquierda, no obstructiva. El origen de las arterias coronarias es normal. Corazón de tamaño normal, no se observa derrame pericárdico. Hipertrofia del tejido adiposo epipericárdico. Válvula aórtica tricúspide. Calcificaciones en arterias coronarias. Tronco arterial pulmonar de calibre normal, sin trombos en sus ramas principales. No se observaron adenopatías ni derrame pleural. Pequeñas imágenes nodulares hipodensas de la glándula tiroides. Vía aérea principal permeable. Engrosamiento difuso de las paredes bronquiales. Enfisema pulmonar paraseptal sustancial y centrolobulillar moderado. No se observa focos de condensación. Engrosamiento septal liso pulmonar bilateral. Algunas bandas parenquimatosas de aspecto cicatricial en el pulmón derecho. No se identificaron nódulos de carácter sospechoso. Sin lesiones óseas de carácter agresivo.
Impresión: Ateromatosis aortocoronaria, con placas de aspecto vulnerable en arco aórtico y aorta descendente. Algunos signos de edema pulmonar. Enfisema pulmonar.